TC de tórax
Hallazgos: Extenso derrame pleural derecho con colapso global del pulmón, por atelectasia pasiva. El árbol bronquial principal se observa permeable. No se observa aumento de grosor ni realce de las hojas pleurales con el medio de contraste. Las estructuras vasculares mediastínicas no presentan alteraciones. Cámaras cardiacas de tamaño normal. No se observa derrame pericárdico. El pulmón izquierdo no presenta alteraciones. Linfonodos paracardiacos discretamente aumentados de tamaño, el mayor de 15 mm de diámetro. Signos de daño hepatico cronico. Esplenomegalia. Ascitis